Hallazgos: Árbol traqueo-bronquial principal permeable. No se observa focos de condensación ni nódulos sospechosos. Persisten las imágenes de dilatación bronquial con impactación mucosa parcialmente calcificada en los segmentos apical y posterior del lóbulo superior derecho, sin cambios. No se observa derrame pleural ni pericárdico. Corazón de tamaño normal. Grandes vasos mediastínicos de trayecto y calibre normales. Persiste discreta dilatación de arterias bronquiales hasta 2.5 mm, sin cambios. No se observa adenopatías hiliares, mediastínicas ni axilares. Esqueleto torácico sin lesiones traumáticas ni infiltrativas evidentes.
Impresión: Sin evidencia de diseminación torácica. Impactación mucosa y dilatación bronquial del lóbulo superior derecho, sin cambios.